TC de tórax

Hallazgos:
Árbol tráqueo-bronquial principal permeable, con engrosamiento de las paredes bronquiales. Grandes vasos mediastínicos de trayecto y calibre normal. Leve enfisema de predominio paraseptal. Patrón en mosaico de atenuación difuso bilateral, con áreas parcheadas de atrapamiento aéreo en espiración. Algunos nódulos pulmonares bilaterales calcificados, el mayor de 8 mm en el segmento posterior del lóbulo superior derecho, benignos. Pequeños nódulos pulmonares periféricos en la língula y en lóbulo inferior izquierdo, el mayor de 5 mm en el segmento superior del lóbulo inferior (imagen 150). No se observa derrame pleural. No se observa linfonodos mediastínicos aumentados de tamaño. Corazón de tamaño normal. Esqueleto sin lesiones destructivas.

Impresión diagnóstica:
Hallazgos compatibles con enfermedad de la vía aérea pequeña (bronquiolitis constrictiva). Enfisema pulmonar leve. Pequeños nódulos pulmonares izquierdos de naturaleza indeterminada.